Descripción de hallazgos:
Tráquea y bronquios principales permeables. Pulmones hipoinsuflados, sin imágenes de condensación ni nódulos sospechosos. Superficies pleurales y pericardio sin alteraciones. Corazón de tamaño normal. Grandes vasos mediastínicos de trayecto y calibre normales. No se observan linfonodos mediastínicos ni axilares aumentados de tamaño. Reservorio de quimioterapia en región pectoral derecha con extremo distal del catéter en vena cava superior. Esqueleto torácico sin lesiones infiltrativas. Leve acuñamiento anterior de los cuerpos vertebrales de T11 y T12. Nódulos tiroideos hipodensos bilaterales de hasta 8 mm.

Impresión:
Estudio sin evidencias de compromiso torácico de primario conocido. Nódulos tiroideos bilaterales.